Tomografía computada de tórax
Hallazgos: Vía aérea central permeable. No se observa imagen de condensación. No se observa derrame pleural ni neumotórax. Grandes vasos mediastínicos de trayecto y calibre conservados, con algunas placas de ateromas parietales aórticas a nivel del arco y en troncos supraaórticos. Corazón de tamaño conservado con extensas placas de ateromas en arterias coronarias. Linfonodos mediastínicos de tamaño normal. Pequeña hernia diafragmática posterior con contenido adiposo.
Impresión: Ateromatosis cálcica de arterias coronarias, aorta troncos supraaórticos.